TC de tórax

Descripción de hallazgos:
Árbol traqueo-bronquial principal permeables. Opacidades nodulares peribronquiolares en los lóbulos superiores, asociadas a fenómenos de impactación mucosa y discreta retracción de la pleura adyacente. No se observa imágenes de condensación. Nódulo subpleural de 6 mm en el segmento basal lateral del lóbulo inferior izquierdo Nódulo completamente calcificado en el segmento basal posterior del lóbulo inferior derecho, benigno. Superficies pleurales y pericardio sin alteraciones. Corazón de tamaño normal. Grandes vasos mediastínicos de trayecto y calibre conservados. Linfonodo prevascular izquierdo de 10 mm, inespecífico. No se observa otras adenopatías mediastínicas. Esqueleto torácico sin alteraciones traumáticas ni infiltrativas. La glándula tiroides se identifica aumentada de tamaño, con nódulos bilaterales, el mayor a izquierda de 12 mm. Disminución difusa de la densidad hepática.

Impresión diagnóstica:
Opacidades peribronquiolares en los lóbulos superiores, de aspecto inflamatorio - residual. Bocio nodular. Esteatosis hepática difusa.